TC DE TÓRAX
DESCRIPCIÓN DE HALLAZGOS: Tráquea y bronquios principales permeables. Opacidad en el LID de significativo mayor tamaño que en examen previo, con bandas retráctiles que determinan bronquiectasias y bronquiolectasias por tracción, y algunos nódulos en su espesor, el mayor de ellos mide 21 mm (imagen 119). Se asocia a opacidades en vidrio esmerilado que comprometen también el LSD y engrosamiento peribroncovascular que se extiende desde el bronquio fuente hacia los bronquios lobares y segmentarios derechos. La opacidad del LSI también ha aumentado de tamaño, observándose más definida, actualmente mide 22mm y muestra similares características que la del LID, con bandas retráctiles y bronquiolectasias por tracción. Enfisema centrolobulillar en el lóbulo superior izquierdo, sin cambios. Numerosos nódulos pulmonares bilaterales, que han aumentado en número y tamaño. Como ejemplo se observan: en segmento anterior del LSD, mide 17 mm (imagen 87); en segmento inferior del LID, en segmento anterior del LSI, mide 14 mm (imagen 76) y en el segmento basal lateral del LII, mide 16 mm (imagen 106). Estructuras vasculares mediastínicas de trayecto normal. Reservorio de quimioterapia en región pectoral izquierda, con extremo distal del catéter en tronco venoso braquicefálico izquierdo. Aumento del número y tamaño de linfonodos mediastínicos, principalmente paratraqueales inferiores y subaórticos. Corazón de tamaño normal.
IMPRESIÓN: Control de Ca de colon, con aumento del número y tamaño de las metástasis pulmonares. Compromiso ganglionar mediastínico, ausente en examen previo. Opacidades del LID y LII y compromiso intersticial derecho de aspecto neoplásico, no evidente en examen previo. Enfisema pulmonar del LSI, sin cambios.